Tomografía computada de tórax

Hallazgos:
En este estudio no dirigido, se identifica un defecto de llene parcial en la bifurcación de la arteria pulmonar izquierda, formando un ángulo agudo con la pared arterial, el que se extiende como defectos de llene parcial rodeados de contraste hacia la rama para el lóbulo superior, segmento lingular y el lóbulo inferior izquierdo, aumentando sus calibres. Se identifica también un defecto de llene completo con aumento del calibre de la arteria pulmonar para el lóbulo inferior derecho. El tronco de la arteria pulmonar mide 32 mm de diámetro. Cámaras cardíacas a derecha aumentadas de tamaño, con una relación VD / VI > 1. El resto de los grandes vasos mediastínicos sin alteraciones. No se observan linfonodos mediastínicos aumentados de tamaño. Superficies pleurales y pericárdicas sin alteraciones. Ocupación en la tráquea superior, y bronquios principales derecho e izquierdo en sus porciones declives, por contenido hipodenso, con escasas burbujas de aire en su interior. El resto de árbol traqueobronquial principal se encuentra permeable. Evaluación limitada del parénquima pulmonar, dado artefacto de movimiento, en éstas condiciones se observan bandas atelectásicas subsegmentarias bibasales, mayores a izquierda. Consolidación parenquimatosa, con pequeñas áreas de lucencia internas yuxta-pleural en forma de cuña en el segmento superior del lóbulo inferior izquierdo. Estructura ósea sin lesiones de aspecto agresivo.

Impresión:
Tromboembolismo pulmonar agudo bilateral, con signos de sobrecarga ventricular derecha. Consolidación del segmento superior del lóbulo inferior izquierdo, con características que sugieren infarto pulmonar. Signos de hipertensión pulmonar. Contenido hipodenso en la vía aérea principal, que podrían corresponder a secreciones, se sugiere estudio dirigido o adquisición post tos.